TC DE TÓRAX

DESCRIPCIÓN DE HALLAZGOS:
Examen técnicamente adecuado, con buena opacificación de la arteria pulmonar hasta sus ramas secundarias. Artefacto de respiración de la paciente. No se observan defectos de llene en el árbol arterial pulmonar compatibles con trombos. Tronco de la arteria pulmonar de 27 mm de diámetro. Cámaras cardiacas, con relación VD/VI < 1. Grandes vasos mediastínicos sin alteraciones. Extensa ateromatosis calcica de la aorta y coronarias. Múltiples adenopatías mediastínicas a nivel paratraqueal inferior derecho. Superficies pleurales y pericardio sin alteraciones. Árbol traqueo-bronquial principal permeable. Opacidades en vidrio esmerilado asimétricas, mayor a derecha, de distribución difusa En las porciones visibles del abdomen se identifica un aneurisma de la aorta abdominal infrarrenal sin cambios inflamatorios del tejido circundante, que mide 42mm de diámetro, con un cuello de 8mm medido desde el borde inferior de la arteria renal izquierda. Múltiples quistes renales bilaterales, el mayor a derecha, bilobulado de hasta 9.7cm.

IMPRESIÓN DIAGNÓSTICA:
Examen sin evidencias de tromboembolismo pulmonar. Opacidades en vidrio esmerilado asimétricas, mayor a derecha de distribución difusa, que puede estar en el contexto de un cuadro inflamatorio- infeccioso. Considerar dentro de lo diagnósticos diferenciales congestion pulmonar o una hemorragia alveolar. Ateromatosis calcio aórtica y coronaria. Múltiples adenopatías mediastínicas a nivel paratraqueal inferior derecho. Quistes renales bilaterales, el mayor a derecha, bilobulado. Aneurisma de la aorta abdominal infrarrenal según lo descrito.